Hallazgos:
Árbol traqueo-bronquial principal permeable. Pulmones sin imágenes de condensación ni nódulos sospechosos. Bandas fibrosas pleuroparenquimatosas en lóbulos superiores de predominio apical, asociadas a condensaciones apicales periféricas y a bronquiectasias por tracción, sin cambios respecto a estudio previo. Escasos pequeños quistes aéreos bilaterales, sin cambios. No hay derrame pleural, pericardio sin alteraciones. Corazón de tamaño normal. Grandes vasos mediastínicos de calibre normal. No se observa linfonodos mediastínicos aumentados de tamaño. Nódulo tiroideo izquierdo hipodenso de 10 mm, sin cambios. Esqueleto torácico sin lesiones traumáticas ni infiltrativas evidentes. Pectus excavatum. Reservorio quimioterapia en región pectoral derecha con un catéter con extremo distal en insinuado en aurícula derecha.

Impresión:
Examen sin evidencia de metástasis torácicas. Hallazgos compatibles con fibroelastosis pleuropulmonar, estable. Resto sin cambios.